Tomografía computada de tórax
Descripción de hallazgos: Engrosamiento de la traquea y calcificaciones en la superficie interna con aspecto de una traqueopatía osteocondroplástica. Leve disminución del lumen traqueal. Engrosamiento bronquial bilateral con estrechez de bronquios basales centrales para el lóbulo inferior derecho Ocupación del lúmen de bronquios en el lóbulo inferior izquierdo por secreciones. Pulmones bien insuflados, sin focos de condensación ni nódulos. No se observa derrame pleural. Grandes vasos de trayecto y calibre conservado. Corazón aumentado de tamaño a expensas del ventrículo izquierdo. Pericardio sin alteraciones. Adenopatía aislada mediastínica superior derecha.
Impresión: Sin evidencias de diseminación de su enfermedad de base. Hallazgos sugerentes de traqueobroncopatía osteocondroplástica con leve estrechez traqueal. Engrosamiento bronquial bilateral con estrechez para bronquios basales derechos que puede estar en el contexto de la enfermedad descrita o corresponder a cambios inflamatorios intercurrentes. Cardiomegalia.